TC de tórax

Descripción de hallazgos:
Válvula aórtica bicúspide funcional, con gruesa calcificación en la comisura de los velos coronarios. Area de apertura de 2,74 cm2 , area de orificio de regurgitación de 0,24 cm2. Aterosclerosis aórtica con pequeñas placas cálcicas en el aspecto anterior y superior del cayado y algunas placas mixtas en la aorta descendente. En el presente examen se observa mayor dilatación de la raíz, de la porción sinotubular y porción ascendente de la aorta. El nacimiento de las arterias coronarias es normal. Medidas de la aorta: Anillo valvular aórtico 32 x 24mm. Porción Sinusal 42 x 48 x 47 mm Unión sino-tubular 47 x 48 mm Aorta ascendente proximal 53 X 49 mm Aorta descendente 26 x 24 mm. Aorta descendente infradiafragmática 18 x 21 mm. Origen común de la arteria carótida derecha con el tronco braquiocefálico derecho. Persiste la leve dilatación fusiforme de 15 x 15 mm del tronco braquiocefálico derecho. Restantes grandes vasos mediastínicos de calibre conservado. El VI en 3 cámaras tiene un diámetro en diástole de 47 mm. El VD en cuatro cámaras presenta un diámetro en diástole de 40 mm. El área estimada aproximada de la aurícula izquierda es de 26 cm². La arteria pulmonar es de calibre normal, mide 22 mm. Pulmones adecuadamente insuflados. Algunas impactaciones mucosas distales en el segmento apical del LSD. No se observa condensaciones ni nódulos pulmonares sospechosos. No se observa derrame pleural ni pericárdico. Esqueleto torácico visible sin lesiones destructivas. Cambios degenerativos discales multisegmentarios.

Impresión:
Dilatación de la raíz aórtica y aneurisma de la aorta ascendente conocido, el que actualmente mide hasta 50 mm. Aorta bicuspide funcional. Leve dilatación de la aurícula izquierda.